TC de tórax
Hallazgos: Examen técnicamente adecuado, con buena opacificación de la arteria pulmonar y sus ramas. No se observan defectos de llene en el árbol arterial pulmonar compatibles con trombos. Tronco de la arteria pulmonar de 35mm de diámetro. Cámaras cardiacas de tamaño conservado, con relación VD/VI < 1. Grandes vasos mediastínicos sin alteraciones, algunas placas calcificadas ateromatosas aórticas. No se observan linfonodos mediastínicos aumentados de tamaño. Árbol traqueo-bronquial principal permeable. Pulmones poco insuflados con nódulo basal posterior izquierdo de 20 mm y presenta realce precoz. Opacidades en vidrio esmerilado de distribución peribroncovascular bilaterales mayor hacia la língula, Atelectasias subsegmentarias bibasales. Esqueleto torácico sin lesiones traumáticas ni infiltrativas evidentes.
Impresión: Examen sin evidencias de tromboembolismo pulmonar. Opacidades pulmonares en vidrio esmerilado bilaterales, más evidentes en el lóbulo superior izquierdo, inespecíficas, que pueden estar en el contexto inflamatorio infeccioso. Nódulo basal izquierdo compatible con implante secundario. Ateromatosis aórtica. Atelectasias subsegmentarias bibasales.